Tomografía computada de tórax
Descripción de hallazgos: Tromboembolismo pulmonar, TVP de extremidad inferior izquierda. Hallazgos. Contraste adecuado de la arteria pulmonar, artefacto por movimiento cardíaco. No se observa defectos de llenado que sugieran trombos. Tronco de la arteria pulmonar de calibre normal. Corazón de tamaño normal, no se observa derrame pericárdico. Calcificaciones en arterias coronarias. Aorta torácica de calibre normal. Aumento de tamaño del lóbulo tiroideo derecho , a expensas de un nódulo hipodenso. No se observaron adenopatías ni derrame pleural. Vía aérea principal permeable. Focos de condensación periféricos en el segmento basal posterior del lóbulo inferior derecho. Sin lesiones óseas de carácter agresivo. Anterolistesis de C7 leve.
Impresión diagnóstica: Sin evidencias de tromboembolismo pulmonar. Pequeños focos de condensación basales derechos. Ateromatosis coronaria. Nódulo tiroideo derecho.